Informe de TC de tórax

Hallazgos:
Vía aérea principal permeable. Leve dilatación bronquial cilíndrica en las bases pulmonares y bronquiectasias varicosas aisladas en el lóbulo superior derecho. Focos de condensación y vidrio esmerilado pequeños de distribución parcheada peribroncovasculares, que comprometen el lóbulo superior izquierdo, lóbulo medio y lóbulos inferiores. Los focos de mayor tamaño del lóbulo medio presentan centro con densidad líquida, de aspecto necrótico. Leve engrosamiento septal liso bilateral. Nódulo pulmonar sólido subpleural de 13 mm en el segmento basal anteromedial del lóbulo inferior izquierdo (imagen 228). Leve derrame pleural bilateral, algo mayor a izquierda. Grandes vasos mediastínicos permeables y de calibre conservado. Calcificaciones parietales aórticas. Corazón de tamaño levemente aumentado, a expensas de cavidades izquierdas. Extensas calcificaciones coronarias. No se observa derrame pericárdico. Hernia hiatal por deslizamiento, con fondo gástrico ascendido al tórax. Adenopatías mediastínicas paratraqueal inferior derecha, subaórticas, paraesofágicas e hiliares bilaterales de hasta 11 mm. Sin lesiones óseas de carácter agresivo. Hipercifosis dorsal.

Impresión:
Focos de condensación y vidrio esmerilado bilaterales, de aspecto inflamatorio - infeccioso. Algunas bronquiectasias bilaterales. Leve derrame pleural bilateral. Algunos signos de edema pulmonar. Nódulo pulmonar del lóbulo inferior izquierdo, de naturaleza indeterminada. Adenopatías mediastínicas e hiliares. Ateromatosis aortocoronaria. Hernia hiatal.